TOMOGRAFÍA COMPUTADA DE TÓRAX

DESCRIPCIÓN DE HALLAZGOS:
Tráquea y bronquios principales permeables. Discreto aumento de grosor difuso de las paredes bronquiales. No se observan focos de condensación ni nódulos pulmonares sospechosos. Nódulos pulmonares calcificados bilaterales menores de 3 mm, benignos. Superficies pleurales sin alteraciones. Corazón de tamaño normal. Pericardio fino. Grandes vasos mediastínicos de calibre y trayecto normal. No se observan linfonodos aumentado de tamaño. Esqueleto torácico sin lesiones traumáticas ni destructivas.

IMPRESIÓN:
Discreto engrosamiento difuso de las paredes bronquiales, posiblemente en relación a hábito tabáquico. Resto del estudio sin hallazgos patológicos.